Hallazgos: Vía aérea principal permeable. No se observan focos de condensación ni nódulos sospechosos. Atelectasias subsegmentarias bibasales. No se observa derrame pleural ni pericárdico. Corazón de tamaño normal. Grandes vasos del mediastino de calibre y trayecto normales. Ateromatosis aórtica. Linfonodos mediastínicos de tamaño normal. Esqueleto torácico sin lesiones destructivas.
Impresión diagnóstica: Atelectasias subsegmentarias bibasales. Ateromatosis aórtica.